Tomografía computada de tórax
Descripción de hallazgos: Tubo endotraqueal con extremo distal en bronquio fuente derecho. No se observan defectos de llene en el árbol arterial pulmonar compatibles con trombos. Tronco de la arteria pulmonar de 33 mm de diámetro. El resto de grandes vasos mediastínicos sin alteraciones. Ateromatosis aórtica. Corazón aumentado de tamaño, con relación VD/VI < 1. No se observan linfonodos mediastínicos aumentados de tamaño. Superficies pericárdicas sin alteraciones. Atelectasia del lóbulo inferior izquierdo. Se observa algunas atelectasias subsegmentarias del lóbulo inferior derecho y lóbulo medio. Esqueleto torácico sin agresivas. Sonda en tubo digestivo con extremo distal infradiafragmático.
Impresión: Examen sin evidencias de tromboembolismo pulmonar. Monointubado del bronquio frente derecho. Atelectasia del lóbulo inferior izquierdo. Atelectasias subsegmentarias del lóbulo inferior derecho y lóbulo medio.